Informe de TC de tórax
Descripción de hallazgos: Han reducido significativamente su tamaño los extensos conglomerados adenopáticos cervicales, supraclaviculares y mediastínicos bilaterales e hiliares derechos. A modo de ejemplo, el conglomerado prevascular mide 12 mm (previamente 27 mm) y en subcarinal ha disminuido de 35 a 22 mm. Árbol traqueo-bronquial principal permeable. Pulmones sin imágenes de condensación ni nódulos sospechosos. Se ha resuelto la atelectasia del segmento lateral del LM, persistiendo leve engrosamiento de las paredes bronquiales y un tenue mosaico bilateral con opacidades parcheadas en vidrio esmerilado, de predomino a derecha. Superficies pleurales y pericárdica sin alteraciones. Corazón de tamaño normal. Grandes vasos mediastínicos de trayecto y calibre normales. Esqueleto torácico sin lesiones traumáticas ni infiltrativas evidentes.
Impresión: Significativa reducción en el tamaño de las adenopatías cervicales, mediastínicas e hiliares derechas descritas previamente. Resolución de la atelectasia parcial del LM. Resto del examen sin variaciones significativas.